TC de tórax
Descripción de hallazgos: Tráquea y bronquios principales permeables y de calibre normal. Enfisema pulmonar bilateral asociado a bulas, de hasta 4.6 cm de diámetro. Compromiso pulmonar bilateral, caracterizado por reticulo intralobulillar, aumento de densidad en vidrio esmerilado, opacidades lineales y bronquiectasias por tracción. No presenta cambios significativos con respecto a examen previo. No se observan nódulos pulmonares. En el mediastno se visualizan numerosos linfonodos todos ellos menores de 10 mm en el eje menor. Corazón de tamaño normal. Grandes vasos de configuración y calibre conservado. Dilatación del esófago torácico.
Impresión: Enfisema pulmonar. Enfermedad pulmonar intersticial fibrosa asociada a colagenopatía.